Tomografía computada de tórax
Antecedentes: Tumor testicular derecho. No se cuenta con exámenes previos.
Descripción de hallazgos: Vía aérea principal permeable. No se observa focos de condensación ni nódulos pulmonares mayores a 5 mm. Pequeño nódulo calcificado en el lóbulo medio, benigno. No se observa derrame pleural. Superficie pleural lisa. Grandes vasos mediastínicos permeables y de calibre conservado. Corazón de tamaño normal, no se observa derrame pericárdico. Linfonodos mediastínicos de tamaño normal. Esqueleto torácico sin lesiones traumáticas o infiltrativas.
Impresión: Sin evidencias de diseminación secundaria.